Informe de TC de tórax

Hallazgos:
Árbol traqueo-bronquial principal permeable. Lesión nodular adyacente a la superficie mediastínica calcificada con componente de partes blandas en el lóbulo superior izquierdo (imagen 183), la cual se observa de mayor tamaño que en estudio previo, mide 32 x 29 mm (antes 23 x13 mm). Ha aparecido otra lesión ovalada calcificada con componente de partes blandas adyacente en la cisura izquierda que mide 16 x 6 mm. Nódulos de 6 mm en el segmento anterior del lóbulo superior derecho (imagen 136) y en el lóbulo inferior derecho (imagen 169), no visibles en estudio previo. También ha aparecido un pequeño nódulo 2 mm calcificado subpleural en el lóbulo inferior izquierdo (imagen 157). Superficies pleurales en pericardio sin alteraciones. Grandes vasos mediastínicos y corazón sin cambios. Reservorio de quimioterapia en la región pectoral izquierda con extremo distal en tronco venoso braquiocefálico izquierdo. Gran hernia hiatal, descrita en estudios previos. Esqueleto torácico sin lesiones infiltrativas.

Impresión:
Lesión sólida nodular calcificada en lóbulo superior izquierdo, que ha crecido con respecto a estudio previo y aparición de otros nódulos bilaterales, sugerentes de implantes secundarios.